TC DE TÓRAX

HALLAZGOS:
Vía aérea principal permeable. No se observa focos de condensación ni nódulos pulmonares sospechosos. No se identifica derrame pleural. Superficies pleurales lisas. Grandes vasos mediastínicos permeables y de calibre conservado. Corazón de tamaño normal. No se observa adenopatías mediastínicas, hiliares ni axilares. Escaso tejido tímico en el mediastino anterior. Esqueleto torácico sin lesiones destructivas.

IMPRESIÓN:
Sin hallazgos patológicos.